Hallazgos:
Árbol traqueobronquial principal permeable. No se observa focos de condensación ni nódulos sospechosos. Atelectasia subsegmentaria medial del lóbulo medio, asociado pequeñas bronquiolectasias. No se observa derrame pleural ni pericárdico. Corazón de tamaño normal. Placas de ateroma en arterias coronarias. Grandes vasos mediastínicos de trayecto y calibre habituales. Placas de ateroma calcificadas en la pared del arco aórtico, origen de troncos supraaórticos y aorta descendente. No se observa adenopatías mediastínicas, hiliares ni axilares. Pequeña lesión hiperdensa de 8 mm en el séptimo arco costal anterior izquierdo, bien delimitada y sin reacción perióstica adyacente, de aspecto no agresivo. No se observa lesiones óseas destructivas. Reservorio de quimioterapia en el plano subcutáneo de la región pectoral derecha con extremo distal en unión cavoatrial. Pequeña hernia hiatal por deslizamiento. Pequeñas calcificaciones mamarias bilaterales, inespecíficas.

Impresión:
Estudio sin evidencia de diseminación torácica de primario conocido. Atelectasia subsegmentaria del lóbulo medio de aspecto crónico. Ateromatosis aortocoronaria.